HALLAZGOS: Árbol tráqueo-bronquial principal permeable. Importante disminución de volumen del lobulo medio, con agrupación de estructuras bronquiales dilatadas con parénquima no aireado. Bronquiectasias y bronquiolectasias en el segmento lingular inferior, con atelectasia de dicho segmentos, que no muestra variaciones significativas en relación a examen previo. En este segmento se observa algunas formaciones quísticas alargadas siguiendo el trayecto de algunos bronquios. Algunas secuelas fibróticas cicatriciales apicales bilaterales. Nódulos menores de 4 mm en segmentos posterior del lóbulo superior, basales anterior y lateral del lóbulo inferior derecho y otro en el segmento superior del lóbulo inferior izquierdo. No se observa derrame pleural. No se observa linfonodos mediastínicos aumentados de tamaño. Grandes vasos mediastínicos de trayecto y calibre normal. Algunas calcificaciones parietales a nivel del cayado de la aorta y segmento abdominal. Corazón de tamaño normal.
IMPRESIÓN: Atelectasia cicatricial del lobulo medio y del segmento lingular inferior. Pequeños nodulos pulmonares de aspecto indeterminado.